Informe de TC de tórax
Hallazgos: Árbol traqueo bronquial principal permeable. Nódulos pulmonares sin cambios de tamaño ni morfología al comparar con estudio anterior. No se observan imágenes de condensación. Grandes vasos mediastínicos sin cambios. Drenaje venoso anómalo del LSD a vena cava superior. Aterosclerosis aórtica y coronaria. Corazón sin variaciones. Pequeña hernia hiatal por deslizamiento. Superficies pleurales y pericárdica sin alteraciones. No se observan linfonodos aumentados de tamaño. No se observa derrame pleural.
Impresión: Nódulos pulmonares bilaterales de naturaleza indeterminada, sin cambios respecto a examen anterior.